Hallazgos: Vía aérea principal permeable. No se observan focos de condensación. Pequeña área de enfisema paraseptal adyacente a la cisura mayor izquierda. Dos pequeño nódulo calcificado izquierdo. Nódulo de 3 mm en el lóbulo superior izquierdo (imagen 32) y otro en el lóbulo inferior izquierdo de 3 mm (imagen 88). Hay tres nódulo en vidrio esmerilado, uno de 12 mm en el límite del segmento anterior y apical del lóbulo superior derecho adyacente al mediastino (imagen 48) y otros dos en el segmento superior del lóbulo inferior izquierdo de 7 y 4 mm (imágenes 53 y 59 respectivamente). No se observan otros nódulos de aspecto sospechoso. No se observa derrame pleural. Corazón de tamaño normal. No se observa derrame pericárdico. Vasos mediastínicos de trayecto y calibre conservado. Ateromatosis calcificada aorto-coronaria y de troncos supra aórticos. No se observan linfonodos mediastínicos o hiliares aumentados de tamaño. Esqueleto torácico sin lesiones óseas traumáticas ni destructivas. Algunos cambios degenerativos en la columna dorsal.
Impresión: Nódulos en vidrio esmerilado en los lóbulos superior derecho y el lóbulo inferior izquierdo de hasta 12 mm. Dos pequeños nódulos sólidos izquierdos. Se sugiere controlar en plazo no mayor de 6 meses con examen sin uso de contraste.